Tomografía computada de tórax

Antecedentes:
Cáncer de mama. Se cuenta con examen de 2013.

Descripción de hallazgos:
Vía aérea principal permeable. Discreto engrosamiento bronquial central bilateral. No se observa focos de condensación ni nódulos de carácter sospechoso. Banda atelectásica lingular. Superficie pleural lisa, sin derrame. Grandes vasos del mediastino permeables y de calibre normal. Corazón de tamaño normal. No se observa derrame pericárdico. No se observa adenopatías. Cambios postratamiento en la mama izquierda. No se observa lesiones óseas destructivas. Esclerosis de las plataformas vertebrales dorsales medias, de aspecto degenerativo.

Impresión:
Sin evidencias de diseminación secundaria.